Tomografía computada de tórax

Hallazgos:
Árbol tráqueo-bronquial principal permeable. Campos pulmonares sin imágenes de condensación. Lobectomía superior derecha. Enfisema centrolobulillar y paraseptal que se hacen confluentes hacia el lóbulo medio y el segmento superior del lóbulo inferior izquierdo. Bulas subpleurales en ambos ápices, lóbulo medio y la mayor en el lóbulo inferior derecho de hasta 8.3cm. Dilataciones bronquiales aisladas en la base izquierda. No se observan nódulos mayores a 3 mm. Grandes vasos mediastínicos de trayecto y calibre normal. Ateromatosis cálcica del arco aórtico. No se observa derrame pleural. No se observa linfonodos mediastínicos aumentados de tamaño. Linfonodo con centro hipodenso en la ventana aorto pulmonar, que mide 6.5mm de diámetro menor. Corazón de tamaño normal. Fracturas de aspecto antiguo del arco posterior de las costillas 8º ,9º y 10º

Impresión diagnóstica:
Enfisema buloso. Lobectomía del lóbulo superior derecho. Fracturas costales antiguas de los arcos costales posteriores 8º, 9º y 10º.